Informe de TC de tórax
Descripción de hallazgos: Aorta de trayecto tortuoso en su porción descendente, de calibre conservado, sin dilataciones aneurismáticas, defectos de llene ni flaps de disección. Resto de los grandes vasos mediastínicos sin alteraciones. No se observa linfonodos mediastínicos aumentados de tamaño. Corazón de tamaño conservado. Superficies pleurales y pericardio sin alteraciones. Árbol traquebronquial principal permeable. Pulmones adecuadamente insuflados, sin imágenes de condensación ni nódulos. Esqueleto torácico sin lesiones.
Impresión: Examen sin evidencias de tromboembolismo pulmonar.